INFORME DE TC DE TÓRAX

HALLAZGOS:
Árbol traqueobronquial principal permeable. No se identifica imágenes de condensación Han aparecido dos nódulos pulmonares sólidos; uno de 7 mm en el segmento apicoposterior del LSI, en su aspecto más cefálico (Imagen 84) y otro de 13mm en el segmento superior de la língula (Imagen 231). No se aprecia derrame pleural. Hernia hiatal. Corazón de tamaño normal. Pericardio sin alteraciones. Grandes vasos mediastínicos de trayecto y calibre conservados. Ateromatosis calcificada aortica y de troncos supraaórticos. No se observa linfonodos mediastínicos aumentados de tamaño. No se aprecia lesiones óseas traumáticas ni destructivas.

IMPRESIÓN DIAGNÓSTICA:
Nódulos pulmonares de reciente aparición consistente con implantes secundarios de primario conocido. Ateromatosis calcificada aortica y de troncos supraaórticos. Hernia hiatal.